TC de tórax

Hallazgos:
Arbol traqueo bronquial principal permeable. Banda atetectásica comprometiendo lóbulo medio, língula y en menor medida los lóbulos inferiores. Opacidad pulmonar parenquimatosa periférica a nivel del seno costofrénico posterior a derecha, poco delimitada. Ambos hemidiafragmas se ven elevados por presencia de ascitis subdiafragmática, no observo derrame pleural. La arteria pulmonar presenta un calibre de 3.6 cm a nivel del tronco, existe una leve disminución de la densidad y aumento del calibre de la arteria interlobar derecha, extendida hacia las ramas segmentarias basales posteriores, lo que sugiere la presencia de un trombo a este nivel. Aorta torácica de calibre normal. Calcificaciones en las arterias coronarias. Corazón de tamaño normal.

Impresión diagnóstica:
Hallazgos sugerentes de tromboembolismo pulmonar del lóbulo inferior derecho, asociado a un pequeño infarto periférico. Ateromatosis coronaria. Signos de hipertensión arterial pulmonar. Elevación de los hemidiafragmas, atelectasias bibasales.